Informe de TC de tórax
Hallazgos: Vía aérea principal permeable. No se observan focos de condensación. Fenómenos atelectásicos en lóbulo inferior derecho. No se observa derrame pleural. Neumotórax laminar derecho. Grandes vasos mediastínicos de calibre y trayecto normales. Corazón de tamaño normal. Leve derrame pericárdico. Linfonodos mediastínicos de tamaño normal. Catéter subclavio derecho con extremo en vena cava superior.
Impresión: Neumotórax laminar derecho. Leve derrame pericárdico.